Informe de TC de tórax

Hallazgos:
Árbol traqueo-bronquial principal permeable. Moderado - severo derrame pleural izquierdo asociado a condensación-atelectasia de los segmentos basal posterior, basal lateral y parte del segmento basal anterior del lóbulo inferior izquierdo. Enfisema centrolobulillar y paraseptal. En el segmento anterior del lóbulo superior derecho se observa un nódulo aplanado de 8mm (imagen 104). Aorta torácica de calibre y trayecto conservado. Placas ateromatosas aórticas y en troncos supraaórticos. No se observan defectos de llene en el árbol arterial pulmonar compatibles con trombos. Tronco de la arteria pulmonar de 23 mm de diámetro. Cámaras cardiacas de tamaño conservado, con relación VD/VI < 1. Pericardio sin alteraciones. Linfonodo paratraqueal superior derecho de 10mm de diámetro menor. Esqueleto torácico sin lesiones traumáticas ni infiltrativas evidentes. Porciones visibles de la vesícula biliar con un cálculo en su interior.

Impresión:
Moderado - severo derrame pleural izquierdo asociado a condensación-atelectasia de gran parte del lóbulo inferior izquierdo. Nódulo aplanado en el lóbulo superior derecho de aspecto benigno. Enfisema centrolobulillar y paraseptal. Linfonodo paratraqueal superior derecho aumentado de tamaño. Ateromatosis aórtica y de troncos supraaórticos. Colelitiasis.